Informe de TC de tórax

Descripción de hallazgos:
Árbol traqueo-bronquial principal permeable. No se observa imágenes de condensación. Atelectasia parcial del lóbulo superior, lóbulo medio y lóbulo inferior derecho. Pequeño nódulo de 4 mm subpleural en lóbulo superior derecho (imagen 56), otro de 3 mm (imagen 54). Severo derrame pleural derecho, con realce de las hojas pleurales. Pericardio sin alteraciones. Corazón de tamaño normal. Grandes vasos mediastínicos de trayecto y calibre normales. Linfonodos paratraqueales inferiores derechos, periesofágicos, paracardíacos derechos y en cadena mamaria derecha, aumentados de tamaño, de hasta 12 mm. Adenopatías axilares derechas, de hasta 13 mm. Esqueleto torácico sin lesiones traumáticas ni infiltrativas evidentes. Quiste renal cortical derecho de aspecto simple de 10 mm y poliesplenia.

Impresión:
Severo derrame pleural derecho con cracaterísticas de exudado. Adenopatías mediastínicas y axilares derechas.